Informe de TC de tórax

Antecedentes:
Herida esternal. Reemplazo de aorta ascendente. Se compara con tomografía del 21 de febrero de 2020.

Hallazgos:
Ha disminuido la cantidad de gas y líquido de la región retroesternal. No han aparecido colecciones. Derrame pericárdico leve. La esternotomía se observa de similares características que en el estudio anterior con leve cantidad de gas en la región superficial. Solución de continuidad de la arteria operatoria en la región inferior. No se identifican lesiones óseas líticas o colecciones superficiales. Válvula aórtica protésica. Aorta de calibre conservado. Arteria pulmonar normal. Corazón sin cambios infiltrativos. Tráquea y bronquios permeables. Banda atelectásicas subsegmentarias bilaterales Atelectasia de los segmentos basales del lóbulo inferior izquierdo y leve derrame.

Impresión:
Disminución del líquido y gas en el mediastino al comparar con estudio anterior. Leve derrame pericárdico. Leve derrame pleural izquierdo y atelectasia en el lóbulo inferior.